Descripción de hallazgos:
Se obtuvo adecuada representación del territorio arterial pulmonar con la inyección de contraste endovenoso, demostrando un tronco de la arteria pulmonar dilatado hasta 35 mm, y múltiples trombos en ramas intrapulmonares por ejemplo un trombo suboclusivo en la rama interlobar derecha extendido hacia las ramas de los lóbulos inferior y medio, otro trombo en rama para el lóbulo superior derecho, ramas segmentarias del lóbulo superior izquierdo, y del lóbulo inferior izquierdo. Traque y bronquios principales permeables. Pulmones bien insuflados, con fenómenos atelectásicos en las bases pulmonares, sin evidencias de infartos pulmonares. Gran hernia hiatal que contiene una totalidad del estómago. Aorta torácica de calibre normal, con algunas calcificaciones en el arco. Corazón de tamaño normal, con rectificación del septo interventricular y una relación de diámetro entre ventrículo derecho y ventrículo izquierdo de aproximadamente 1 es a 1. No hay derrame pleural ni derrame pericárdico.

Impresión diagnóstica:
Tromboembolismo pulmonar bilateral multisegmentario. Signos de sobrecarga del ventrículo derecho. Signos de hipertensión pulmonar. Gran hernia hiatal.